Informe de TC de tórax
Hallazgos: Árbol traqueo-bronquial principal permeable. Algunas bronquiectasias cilíndricas aisladas de las bases pulmonares y lóbulos superiores. Pulmones adecuadamente insuflados, sin imágenes de condensación. Leve enfisema paraseptal y trazas de enfisema centroacinar. Nódulos pulmonares sólidos, el de mayor tamaño de 7 mm en el segmento superior del lóbulo inferior derecho (imagen 206), sin cambios. Otros micronódulos descritos en el examen previo no han variado significativamente su tamaño. Se ha agregado una opacidad nodular subpleural en el lóbulo medio de 6 mm (imagen 217). No se observa derrame pleural. Corazón de tamaño normal. Pericardio sin alteraciones. Grandes vasos mediastínicos de trayecto y calibre normales. Algunas placas ateromatosas calcificadas en aorta y coronarias. No se observa linfonodos mediastínicos aumentados de tamaño. Esqueleto torácico sin lesiones. Reservorio de quimioterapia subclavicular derecho con extremo distal de catéter en vena cava superior.
Impresión: Nódulos pulmonares derechos, estables. Pequeña opacidad nodular del lóbulo medio, inespecífica. Bronquiectasias bilaterales, sin cambios Ateromatosis aortocoronaria. Mínimo enfisema pulmonar.